Informe de TC de tórax

Descripción de hallazgos:
Prótesis valvular aórtica, no se observa colecciones periprotésicas. Aorta torácica permeable, no se observa flap de disección ni hematoma intramural. Prótesis de aorta ascendente, el material hipodenso irregular organizado extraprotésico descrito previamente no ha variado en morfología ni tamaño. El diámetro máximo de la raíz aórtica a 39 mm. Botones coronarios y troncos supraaórticos permeables. No se observa placas de ateroma aórticas ulceradas, sólo algunas pequeñas placas parcialmente calcificadas en el arco distal y aorta abdominal. Corazón de tamaño normal, no se observa derrame pericárdico. No se identifica derrame pleural. Adenopatía paratraqueal inferior derecha de 12 mm. Tronco de la arteria pulmonar de calibre normal, sin trombos en sus ramas principales. Hernia hiatal por deslizamiento, con mínima cantidad de líquido adyacente. Vía aérea principal permeable. Enfermedad pulmonar intersticial caracterizada por retículo y vidrio esmerilado periférico bilateral de predominio basal, con aisladas bronquiolectasias por tracción, que no ha variado, no ha aparecido panal. No se observa condensaciones ni nódulos de carácter sospechoso. Alambres de esternotomía continuos. Electrodos epicárdicos.

Impresión:
Examen sin cambios significativos respecto a estudios previos.